Tomografía computada de tórax

Descripción de hallazgos:
Árbol tráqueo-bronquial principal permeable. Grandes vasos mediastínicos de trayecto y calibre normal. Parénquima pulmonar sin imágenes de condensación. Nódulos subpleurales alargados y triangulares, el mayor es un nódulo adosado de 5 mm en segmento basal posterior del lóbulo inferior izquierdo. No se observa derrame pleural. No se observa linfonodos mediastínicos aumentados de tamaño. Corazón de tamaño normal.

Impresión:
Nódulos pulmonares compatibles con linfonodos.